Tomografía computada de tórax

Hallazgos:
Árbol traqueo-bronquial principal permeable. Se ha realizado resección completa del lóbulo medio, con atelectasias en banda cicatricial y clips quirúrgicos en su espesor. Ha aparecido una opacidad pulmonar focal periférica a nivel del segmento basal lateral del lóbulo inferior derecho. Derrame pleural derecho, de leve cuantía. Pericardio sin alteraciones. Corazón de tamaño normal. Grandes vasos mediastínicos de trayecto y calibre normales. No se observa linfonodos mediastínicos aumentados de tamaño. Han aparecido dos linfonodos de hasta 7 mm paratraqueales superiores derechos, inespecíficos. Esqueleto torácico sin lesiones traumáticas ni infiltrativas evidentes. Han aparecido focos escleróticos en sexto y séptimo arcos costales derechos. Reservorio de quimioterapia en la región pectoral derecha, con extremo en vena cava superior. Colección líquida bien delimitada en el plano muscular posterolateral de la pared torácica a derecha, de 44 mm, asociada a leve aumento de densidad del tejido circundante.

Impresión:
Signos de lobectomía media. Opacidad pulmonar focal periférica del lóbulo inferior derecho, inespecífica, pudiera ser residual postquirúrgica. Se sugiere controlar. Derrame pleural derecho, de leve cuantía. Colección líquida en el plano muscular de la pared torácica derecha. Focos escleróticos costales derechos, inespecíficos.